INFORME DE TC DE TÓRAX

HALLAZGOS:
Árbol tráqueo-bronquial principal permeable. Grandes vasos mediastínicos de trayecto y calibre normal. Pulmones bien insuflados, sin sombras de condensación. Nódulo de 2 mm de diámetro en segmento anterior basal del lóbulo inferior derecho y otro nódulo calcificado de 2 mm de diámetro en segmento lateral basal del mismo lóbulo, ambos sin cambios significativos con respecto a examen previo. Ha aparecido nodulo de 3 mm en el segmento lingular inferior. No se observa derrame pleural. No se observa linfonodos mediastínicos aumentados de tamaño. Corazón de tamaño normal.

IMPRESIÓN DIAGNÓSTICA:
Nódulo pulmonar de aparición reciente en el segmento lingular inferior. Los otros pequeños nódulos permanecen estables.